TC de tórax

Descripción de hallazgos:
Tráquea y bronquios principales permeables. Pulmones adecuadamente insuflados. No se observan imágenes de condensación ni nódulos. Pequeñas retracciones pleurales apicales de aspecto cicatricial. No se identifica derrame pleural. Corazón de tamaño normal. Pequeña cantidad de líquido pericárdico. Grandes vasos mediastínicos de trayecto y calibre conservado. No se identifica linfonodos mediastínicos aumentado de tamaño. Esqueleto torácico sin lesiones óseas traumáticas ni destructivas. Pequeña hernia de Bochdalek bilateral, mayor a derecha, con protrusión de tejido adiposo, sin signos de complicación.

Impresión:
Examen sin hallazgos significativos.